Informe de TC de tórax

Hallazgos:
Vía aérea principal permeable. Compromiso pulmonar bilateral con discreta disminución del componente en vidrio esmerilado y mayor definición del componente reticular, de similar cuantía y extensión que en estudio previo. No se observa derrame pleural ni neumotórax. Grandes vasos mediastínicos de tamaño normal. Corazón de tamaño conservado. Linfonodos mediastínicos prevasculares, paratraqueales superiores e inferiores y subcarinales levemente aumentados de tamaño.

Impresión diagnóstica:
Compromiso pulmonar difuso compatible con diagnóstico de referencia, con mayor componente reticular lo que puede indicar organización. Linfonodos mediastínicos levemente aumentados de tamaño, sin cambios.